Informe de TC de tórax

Hallazgos:
Prótesis de mama bilateral.Examen técnicamente adecuado, con buena opacificación de la arteria pulmonar y sus ramas. No se observan defectos de llene en el árbol arterial pulmonar compatibles con trombos. Tronco de la arteria pulmonar de 22 mm de diámetro. Cámaras cardiacas de tamaño conservado, con relación VD/VI < 1. Grandes vasos mediastínicos sin alteraciones. No se observan linfonodos mediastínicos aumentados de tamaño. Superficies pleurales y pericardio sin alteraciones. Árbol traqueo-bronquial principal permeable. Pulmones adecuadamente insuflados, sin imágenes de condensación ni nódulos. Como variante se observa un lóbulo ácigos a derecha. Esqueleto torácico sin lesiones. Enfisema subcutáneo de las partes blandas de la región abdominal, dorsal y periprotésicas.

Impresión:
Examen sin evidencias de tromboembolismo pulmonar. Enfisema subcutáneo de las partes blandas de la región abdominal, dorsal y periprotésicas.